Tomografía computada de tórax

Hallazgos:
Vía aérea principal permeable. No se observan focos de condensación. Algunos nódulos pulmonares bilaterales, el mayor de ellos y mejor definido en el segmento posterior del lóbulo inferior derecho, de 4 mm. Densidades nodulares centrolobulillares periféricas en los lóbulos superiores, posiblemente en relación con hábito tabáquico. Tenues opacidades micronodulares en la periferia del segmento superior del lóbulo inferior derecho, inespecíficas. No se observa derrame pleural ni neumotórax. Vasos mediastínicos de calibre normal, con placas de ateroma calcificadas parietales aórticas. Corazón de tamaño normal. Linfonodos mediastínicos de tamaño normal.

Impresión:
Pequeños nódulos pulmonares bilaterales de naturaleza indeterminada. Ateromatosis cálcica aórtica.